Tomografía computada de tórax

Descripción de hallazgos:
Aorta torácica de calibre y trayecto conservados en todos sus segmentos. No se evidencia hematomas, estenosis ni flap de disección, tampoco signos de sangrado activo. Placas de ateroma parietales de predominio hipodenso. Troncos supraaórticos permeables y de configuración habitual, elongados. Tronco de la arteria pulmonar de 21 mm de diámetro a sin trombos en sus ramas principales. Las ramas lobares y segmentarias derechas se encuentran disminuidas de calibre. Leve dilatación de arterias bronquiales, que se dirigen fundamentalmente al hilio pulmonar derecho. Aumento de tamaño de las cavidades cardíacas izquierdas. Ateromatosis coronaria. Marcapasos en tejido celular subcutáneo de la región pectoral izquierda, con electrodos continuos en orejuela derecha y en VD, este último determina una perforación apical, su extremo distal se ubica en el tejido adiposo epipericárdico, no se observa derrame pericárdico ni hematoma asociado. Linfonodos mediastínicos de tamaño normal. Pequeña hernia hiatal por deslizamiento. Árbol traqueo-bronquial principal permeable. Engrosamiento bronquial de predominio en lóbulos inferiores. Secreciones en el lumen de la tráquea proximal y en la vía aérea distal. Atelectasias quísticas y en los segmentos posterior del lóbulo superior derecho y superior del lóbulo inferior derecho, asociadas a bandas parenquimatosas retráctiles. El pulmón derecho presenta hiperinsuflación y disminución de calibre de las estructuras vasculares. Enfisema centroacinar leve. No se observa focos de condensación ni nódulos sospechosos. Pequeños nódulos calcificados bilaterales menores de 3 mm, benignos. Hemangioma del cuerpo vertebral T7. Cambios degenerativos multisegmentarios de la columna dorsal, con incurvación escoliótica de convexidad derecha. Leve enfisema partes blandas pectoral izquierdo. Glándula tiroides aumentada de tamaño, con pequeños nódulos hipodensos.

Impresión:
Sin evidencia de sangrado activo torácico. Pequeña perforación ventricular derecha por electrodo marcapasos, sin evidencia de complicación. Dilatación de cámaras cardíacas izquierdas. Bronquiectasias, cambios cicatriciales y signos de bronquiolitis constrictiva en el pulmón derecho. Dilatación de arterias bronquiales. Enfisema pulmonar. Ateromatosis aórtica y coronaria. Pequeña hernia hiatal. Bocio nodular.